Hallazgos:
Se obtiene contraste adecuado de la arteria pulmonar y sus ramas. El tronco de la arteria pulmonar tiene calibre normal. No se observa defecto de llene sugerente de trombo. Cámaras cardiacas de tamaño normal. Relación ventrículo derecho-ventrículo izquierdo menor a 1. Pequeños focos de condensación en los segmentos basales de los lóbulos inferiores, posiblemente como fenómenos atectásicos en paciente post operado. El árbol traqueo bronquial principal se observa permeable.

Impresión diagnóstica:
Examen negativo para tromboembolismo pulmonar.